Informe de TC de tórax
Hallazgos: Tráquea permeable y bronquios principales permeables. Masa hiliar derecha con aspecto de adenopatias confluentes, de aproximadamente 3 cm de diametro que infiltra y oblitera completamente los bronquios del LM y bronquio interlobar derecho. La arteria interlobar está englobada por dicha masa y su calibre disminuido. Las venas pulmonares están respetadas. Adenopatias confluentes en el hilio izquierdo obliterando la vena pulmonar superior izquierda, el bronquio del segmento anterior del LSI y englobando parcialmente ramas arteriales del LS. Un conglomerado similar subhiliar izquierdo oblitera casi completamente la vena pulmonar inferior izquierda. Numerosos nódulos sólidos bilaterales de distribución aleatoria, compatibles con diseminación secundaria. En la língula forman masas de hasta 40,12 mm. Aumento de grosor del intersticio axial y periférico en el pulmón izquierdo, el que se observa disminuido de volumen, sugerente de compromiso del conectivo linfático. Bbandas atelectásicas subsegmentarias bibasales. No se identifica derrame pleural ni pericárdico. Corazón de tamaño conservado. Grandes vasos mediastínicos permeables y de calibre conservado. Adenopatía supraclavicular izquierda de 17 mm Adenopatías axilares derechas. Lesión mamaria izquierda de densidad de partes blandas, con engrosamiento de hasta 40 mm, retráctil que contacta la superficie cutánea, con múltiples nódulos satélites. Extensa lesión de aspecto infiltrativa axilar derecha de densidad de partes blandas, con calcificaciones en su interior, que infiltra todos los planos musculares adyacentes. Hernia hiatal. No se observan lesiones óseas traumáticas ni infiltrativas evidentes.
Impresión: Extensa lesión de mama izquierda de aspecto neoplásico con infiltración axilar y diseminación metastásica ( adenopatías hiliares bilaterales, metástasis pulmonares, y signos de linfangitis carcinomatosa).